TC de tórax

Hallazgos:
Árbol traqueobronquial principal permeable. No se identifican focos de condensación . Nódulo pulmonar sólido ovalado en el segmento lateral del lóbulo medio que mide 10 x 6 mm (imagen 170). Atelectasias bibasales posiblemente por hipoventilación. Superficies pleurales y pericardio sin alteraciones. Corazón de de tamaño aumentado de forma global. Dilatación aneurismática de aorta ascendente, de hasta 37 mm. Ateromatosis aórtica. No se identifican linfonodos mediastínicos mayores de 10 mm. Fractura del húmero proximal derecho con rasgo transverso en el cuello quirúrgico, cabalgada con ascenso de aproximadamente 30 mm y desplazamiento hacia medial 16 mm del fragmento distal, asociada fractura conminuta de la tuberosidad mayor. Se identifican aumento de volumen del los músculos pectorales y deltoides del lado ipsilateral y aumento de densidad del tejido adiposo mamario derecho.

Impresión:
Nódulo pulmonar en lóbulo medio de aspecto inespecífico. Fractura conminuta de húmero proximal cabalgada y desplazada, asociado a hematoma en pectorales y deltoides.